TC de tórax
Descripción de hallazgos: Aorta torácica de calibre y trayecto normal. No se observan flap de disección, hematomas intramurales ni úlceras penetrantes. Persiste engrosamiento parietal concéntrico difuso desde la raíz aórtica con compromiso hacia distal hasta segmentos visibles de aorta abdominal. El compromiso se extiende hacia troncos supraaórticos, con mayor compromiso de la carótida común izquierda, estable con respecto a examen previo. Finas calcificaciones intimales de aorta ascendente, arco aórtico y aorta descendente. La arteria bronquial derecha que es prominente, mide aproximadamente 3 mm y de forma, a partir de múltiples ramas finas provenientes de de la subclavia derecha e intercostales. Arteria bronquial izquierda muy fina. No se observan dilataciones aneurismáticas en el trayecto aórtico. La aorta ascendente mide 37 mm y su segmento descendente 19 mm sin cambios con respecto a examen previo. Arteria pulmonar de calibre y trayecto normal, mide 26 mm. Persisten signos de suboclusión de la arteria segmentaria del lóbulo inferior derecho, sin cambios. No se observan defectos de llene intraluminales sugerentes de trombos agudos. Tráquea y bronquios principales permeables. Engrosamiento concéntrico de las paredes de ambos bronquios principales, mayor a derecha, no asociado a estenosis, lo que ha aumentado con respecto a examen previo. Nódulo pulmonar de 5 mm en el segmento basal lateral del lóbulo inferior izquierdo (imagen 146), estable con respecto a examen previo. Opacidades lineales, basales derechas y del lóbulo medio, de aspecto cicatricial. Aumento del número de linfonodos mediastínicos, menores de 10 mm. Corazón de tamaño normal. Pericardio fino.
Impresión: Cambios de aspecto inflamatorio de la pared de ambos bronquios principales mayor a derecha, que ha aumentado respecto a estudio previo. Arteria bronquial derecha prominente. Cambios de aspecto inflamatorio de la pared de la aorta torácica y troncos supraaórticos, con finas calcificaciones intimales, estable con respecto a examen previo. Estenosis filiforme de aspecto crónica de la arteria interlobar derecha.